Descripción de hallazgos: Árbol traqueobronquial principal permeable. No se observa focos de condensación ni nódulos de aspecto sospechoso. Superficies pleurales y pericárdicas sin alteraciones. Corazón de tamaño normal. Grandes vasos mediastínicos de trayecto y calibre conservados. Linfonodos mediastínicos de tamaño normal. Esqueleto torácico sin lesiones traumáticas ni destructivas evidentes. Reservorio de quimioterapia a nivel pectoral izquierdo con extremo distal en vena cava superior.
Impresión: Examen sin evidencias de diseminación torácica de su enfermedad de base.